Hallazgos:
Examen técnicamente adecuado, con buena opacificación de la arteria pulmonar y sus ramas. Se observan defectos de llene compatibles con trombos de aspecto agudo en las arterias segmentarias de los segmentos anterior y posterior del lóbulo superior derecho, arterias segmentarias de los segmentos medial y lateral del lóbulo medio, y otro trombos en la arteria segmentaria lingular. Tronco de la arteria pulmonar de 25 mm de diámetro. Cámaras cardiacas de tamaño conservado, con relación VD/VI < 1. Pericardio sin alteraciones. Grandes vasos mediastínicos de trayecto conservado. Placas de ateroma parcialmente calcificadas en aorta y coronarias. No se observan linfonodos mediastínicos aumentados de tamaño, algunos de ellos calcificados. Árbol traqueo-bronquial principal permeable, con escasas secreciones traqueales y extremo distal de tubo endotraqueal a 50 mm de la carina. Persisten las atelectasias de gran parte de los lóbulos inferiores, de menor cuantía a izquierda y del segmento posterior del lóbulo superior derecho. También persisten las atelectasias subsegmentarias del lóbulo medio, similares a estudio previo,. Derrame pleural derecho moderado sin variaciones y leve disminución a izquierda, sin signos de organización y densidad de agua. Han aparecido algunas opacidades parchados de vidrio esmerilado bilaterales, de predominio en ambos lóbulos superiores. Esqueleto torácico sin lesiones traumáticas o infiltrativas. Marcapasos en hemitórax anterior izquierdo, con extremos de electrodos en orejuela derecha y pared septal apical del VD. Catéter venoso central derecho con extremo distal insinuado en aurícula derecha. Piccline en tronco venoso braquiocefálico derecho. Sonda enteral avanzada a estómago

Impresión diagnóstica:
Tromboembolismo pulmonar bilateral agudo, sin signos de sobrecarga ventricular derecha. Derrame pleural bilateral moderado a derecha y leve a izquierda. Atelectasias parciales bilaterales. Opacidades en vidrio esmerilado bilaterales que pueden estar en contexto inflamatorio.